Tomografía computada de tórax

Hallazgos:
Árbol traqueo-bronquial principal permeable. No se observa imágenes de condensación. No se observa nódulos mayores a 5 mm. Superficies pleurales y pericardio sin alteraciones. Corazón de tamaño normal. Calcificaciones coronarias. Grandes vasos mediastínicos de trayecto y calibre normales. Ateromatosis calcificada aortica y de troncos supraaórticos. No se observa linfonodos mediastínicos mayores de 10 mm, y algunos calcificados. Esqueleto torácico sin lesiones infiltrativas. Secuelas de fracturas costales anteriores derechas. Foco de enostosis en el cuarto arco costal anterior izquierdo. Aumento de tamaño de la glándula tiroides, con algunos nódulos hipodensos. Reservorio subcutáneo pectoral derecho con catéter con extremo distal en vena cava superior.

Impresión:
Ateromatosis aortocoronaria. Bocio nodular.